Hallazgos:
Tráquea y árbol bronquial principal permeable. Han disminuido significativamente de tamaño algunos de los nódulos previamente descritos, el de mayor tamaño en el lóbulo inferior derecho, previamente medía 14 mm y actualmente mide 9 mm (imagen 189), otro lingular disminuye de 10 a 5 mm (161). Otros han desaparecido. Disminución del engrosamiento septal interlobulillar y del intersticio axial bilateral. No se observa focos de condensación. Cambios actínicos pulmonares anteriores derechos. Ha disminuido el derrame pleural derecho, sin signos de loculación. No se observa neumotórax. Corazón de tamaño normal. No se observa derrame pericárdico. Grandes vasos mediastínicos de calibre y trayecto conservados. El tronco de la arteria pulmonar mide 25 mm. Defectos de llenado y dilatación en ramas subsegmentarias de la arteria pulmonar anterior del lóbulo superior derecho, basales anterior y posterior del lóbulo inferior derecho y basal anteromedial del lóbulo inferior izquierdo compatibles con trombos, en este estudio no angiográfico. Ateromatosis calcificada en la aorta descendente. Secuelas de trombosis yugular interna izquierda. En este control no se observa adenopatías mediastínicas ni hiliares. El tejido con densidad partes blandas en relación al hilio derecho también ha disminuido significativamente de tamaño, p.ej., en el plano axial medía 28 mm y ahora mide 20 mm. Nódulos tiroideos bilaterales. Ha aparecido esclerosis del cuerpo vertebral de T12, con hundimiento de la plataforma superior, esclerosis del cuerpo vertebral de T5 y L4, este último asociado a áreas de osteólisis. Otros pequeños focos escleróticos no mayores de 5 mm en esternón y algunas vértebras, inespecíficos. Mastectomía derecha. Reservorio de quimioterapia pectoral izquierdo con extremo distal del catéter en vena braquiocefálica izquierda.

Impresión diagnóstica:
Tromboembolismo pulmonar agudo subsegmentario bilateral, sin signos de sobrecarga ventricular derecha. Control de nódulos pulmonares bilaterales, los cuales han desaparecido o disminuido significativamente de tamaño. Resolución de las adenopatías mediastínicas. Disminución del tejido partes blandas hiliar derecho, del derrame pleural derecho y del compromiso intersticial bilateral. Lesiones óseas mixtas de T5, T12, L4, de aspecto agresivo. Nódulos tiroideos.